Tomografía computada de tórax
Descripción de hallazgos: Árbol traqueo-bronquial principal permeable. No se observa focos de condensación. Múltiples nódulos pulmonares sólidos bilaterales, de distribución aleatoria, de distintos tamaños, el mayor en el segmento basal anteromedial del lóbulo inferior izquierdo, mide 14 mm (imagen de 206). Condensación nodular retráctil peribroncovascular en el lóbulo inferior derecho de 30 mm (185). Engrosamiento septal nodular bilateral difuso y pequeños nódulos en la superficie pleural y en las cisuras. Líquido pleural laminar derecho. Corazón de tamaño normal. Pericardio sin alteraciones. Calcificaciones en arterias coronarias. Dilatación de la raíz aórtica y aorta ascendente, esta última mide 40 mm. Leve dilatación de la arteria pulmonar que tiene un calibre de 31 mm. Calcificaciones parietales aórticas. Adenopatías mediastínicas, la de mayor tamaño paratraqueal inferior derecha de 14 mm. Linfonodos axilares derechos agrupados menores de 10 mm. Masa mamaria derecha sólida espiculada de aproximadamente 39 mm de eje mayor Múltiples lesiones osteolíticas en cuerpos y elementos posteriores vertebrales , esternón, escápula izquierda y arcos costales.
Impresión: Masa mamaria derecha de aspecto neoplásico. Nódulos pulmonares bilaterales y lesiones osteolíticas múltiples, de aspecto metastásico. Engrosamiento septal nodular pulmonar bilateral, sugerente de linfangitis carcinomatosa. Adenopatías mediastínicas. Ateromatosis aortocoronaria y de vasos supraaórticos. Dilatación de la raíz aórtica y aorta ascendente. Leve dilatación de la arteria pulmonar.